TOMOGRAFÍA COMPUTADA DE TÓRAX
HALLAZGOS: Examen técnicamente adecuado, con buena opacificación de la arteria pulmonar y sus ramas. Se observa un gran defecto de llene que compromete la arteria pulmonar derecha y todas sus ramas segmentarias, y otro defecto que compromete la arteria pulmonar izquierda y sus ramas segmentarias apicoposterior, lingular y para los segmentos del lóbulo inferior izquierdo. Dichos defectos son centrales y producen dilatación de los vasos comprometidos, con las características de trombos agudos. Tronco de la arteria pulmonar de calibre aumentado, mide hasta 39 mm de diámetro. Aumento de la relación VD/VI mayor a 1, con desviación del tabique interventricular hacia izquierda, compatible con sobrecarga ventricular derecha. El resto de los grandes vasos mediastínicos sin alteraciones significativas. Ateromatosis cálcica de la aorta torácica. Algunas burbujas aéreas en vena yugular, subclavia y tronco braquiocefálico izquierdo. No se observan linfonodos mediastínicos aumentados de tamaño. Superficies pleurales y pericardio sin alteraciones. Árbol traqueo-bronquial principal permeable. Pulmones hipoinsuflados, con áreas de vidrio esmerilado en mosaico y leve engrosamiento septal mayor hacia los ápices. No se observan imágenes de condensación ni nódulos. Cambios degenerativos en esqueleto torácico multisegmentarios. Dilatación de la vía biliar extrahepática sin factor obstructivo evidente. Múltiples imágenes de aspecto quístico renales bilaterales.
IMPRESIÓN DIAGNÓSTICA: Tromboembolismo pulmonar bilateral multisegmentario con compromiso de ramas principales, con signos de sobrecarga de cámaras derechas, de aspecto agudo. Focos de densidades en vidrio esmerilado, podrían estar en contexto de hipoinsuflación. Dentro de los diagnósticos diferenciales considerar edema intersticial pulmonar. Ateromatosis aórtica.